TC de tórax
Hallazgos: Árbol tráqueo-bronquial principal permeable. Grandes vasos mediastínicos de trayecto y calibre normal. Pulmones bien insuflados, sin sombras de condensación ni nódulos. No se observa derrame pleural ni neumotórax. Corazón de tamaño normal. Pericardio sin alteraciones. No se observa linfonodos mediastínicos aumentados de tamaño. Defecto de la escápula y fracturas consolidadas en el arco posterior de las cuarta y quinta costillas derechas.
Impresión: Examen sin hallazgos patológicos.